TC de tórax
Hallazgos: Árbol traqueo-bronquial principal permeable. Pulmones hipoinsuflados. No observo imágenes de condensación. Atelectasias bibasales subsegmentarias. Nódulo sólido del segmento anterior del lóbulo superior derecho de 8 mm (Imagen 70). Pequeños nódulos sólidos apicales bilaterales de 4 mm a derecha y 5 mm a izquierda. Enfisema centrolobulillar leve, principalmente en lóbulos superiores. No se observa derrame pleural ni pericárdico.No hay neumotórax. Corazón de tamaño aumentado. Tronco de la arteria pulmonar mide 30 mm.de diámetro. Resto de los grandes vasos mediastínicos de trayecto y diámetro normales. Ateromatosis calcificada del arco aórtico, aorta descendente y de vasos supraaórticos. No se observan linfonodos mediastínicos aumentados de tamaño. Esqueleto torácico sin lesiones.
Impresión diagnóstica: Nódulos pulmonares de naturaleza indeterminada. Enfisema centrolobulillar de lóbulos superiores. Atelectasias subsegmentarias. Ateromatosis aórtica y de vasos supraaórticos.